TC DE TÓRAX

HALLAZGOS:
Árbol tráqueo-bronquial principal permeable. Pulmones bien insuflados. No se observan imágenes de condensación ni nódulos sospechosos mayores de 3 mm. Nódulo calcificado y otro subpleural derechos, de aspecto benigno. Superficies pleurales y pericardio sin alteraciones. Corazón de tamaño normal. Grandes vasos mediastínicos de trayecto y calibre normal. Pequeña placa calcificada en arco aórtico. No se observa linfonodos mediastínicos mayores de 10 mm. Lesión cistoidea en cuerpo vertebral de T6, de aspecto no agresivo.

IMPRESIÓN DIAGNÓSTICA:
Leve ateromatosis aórtica.